INFORME DE TC DE TÓRAX
HALLAZGOS: Árbol tráqueo-bronquial principal permeable. Grandes vasos mediastínicos de trayecto y calibre normal. Pulmones bien insuflados, sin imágenes de condensación ni nódulos. No se observa derrame pleural. Adenopatía paracardiaca de 9 mm en grasa epipericárdica. Corazón de tamaño normal. Múltiples lesiones focales en ambos lóbulos hepáticos, con adenopatías regionales y leve ascitis. En el tejido subcutáneo de la pared abdominal se identifican imágenes nodulares que podrían corresponder a implantes secundarios.
IMPRESIÓN DIAGNÓSTICA: Adenopatía de 9 mm paracardiaca derecha. Múltiples lesiones focales hepáticos, que pueden corresponder a implantes secundarios con adenopatías regionales y leve ascitis. Se sugiere complementar estudio con TC de abdomen y pelvis. Múltiples nódulos de la pared abdominal que pueden corresponder a implantes secundarios.